TC de tórax

Hallazgos:
Árbol tráqueo-bronquial principal permeable. Leve engrosamiento bronquial bilateral. Pulmones adecuadamente insuflados. Linfonodo de 5 mm (imagen 65) en relación a la cisura mayor derecha. Superficies pleurales y pericardio sin alteraciones. Corazón de tamaño normal. Grandes vasos mediastínicos de trayecto y calibre normales. No se observa linfonodos mediastínicos aumentados de tamaño. Esqueleto torácico sin lesiones.

Impresión:
Examen sin hallazgos significativos.